TOMOGRAFÍA COMPUTADA DE TÓRAX

DESCRIPCIÓN DE HALLAZGOS:
Nodulos pulmonares bilaterales menores a 1 cm de diámetro, sin variaciones con respecto a examen previo. Superficies pleurales normales. Grandes vasos de configuración y calibre conservado. Corazón de tamaño normal. Disminución de tamaño de adenopatia de cadena mamaria interna derecha (de 2,2 cm a 1,8 cm). Linfonodos paratraqueales superiores y pre-vasculares aumentados de tamaño de hasta 10 mm. de diámetro, sin variaciones signifificativas. Disminución de tamaño de adenopatías paracardíacas (de 1,9 cm a 1,7 y de 2,7 a 2,5 cm).

IMPRESIÓN:
Nódulos pulmonares bilaterales sin variaciones significativas. Discreta reducción de tamaño de adenopatias de la cadena mamaria interna y paracardiacos.